Informe de TC de tórax
Hallazgos: Vía venosa yugular interna derecha con extremo distal en vena cava superior. Vía venosa subclavia izquierda con extremo distal a nivel del a vena cava superior. Tubo traqueal bien posicionado. Sonda enteral por esófago distal con extremo distal infradiafragmático. Árbol traqueo-bronquial principal permeable. Moderado derrame pleural bilateral y atelectasias pasivas de lóbulos inferiores. Opacidad de aspecto residual en el segmento apical del LSD. Nódulos sólidos que contactan la cisura, de 5 mm, en el segmento posterior del LSD. Corazón de tamaño normal. No se observa derrame pericárdico. Grandes vasos mediastínicos de trayecto y calibre normales. No se observan linfonodos mediastínicos aumentados de tamaño. Fracturas costales de arcos posteriores bilaterales, parcialmente consolidadas.
Impresión: Moderado derrame pleural bilateral con atelectasia pasiva de ambos lóbulos inferiores, sin cambios significativos respecto a estudio previo. Fracturas costales bilaterales.